TC de tórax
Hallazgos: Vía aérea central principal permeable. Diminución de volumen de ambos lóbulos inferiores. Similar extensión y distribución del compromiso pulmonar intersticial conocido, caracterizado por retículo periférico de predominio basal asociado a bronquiectasias por tracción y vidrio esmerilado. Resolución de los focos confluentes de vidrio esmerilado y de probable de origen infeccioso inflamatorio en el LII y en el segmento posterior del LSI. No se ha agregado panal. No se identifican focos de condensación ni nódulos pulmonares sospechosos. Corazón de tamaño normal. Leve a moderado derrame pericárdico con densidad líquida y espesor de hasta 12 mm. Superficies pleurales sin alteraciones. Aorta torácica de calibre y trayecto habituales. El tronco de la arteria pulmonar mide hasta 30 mm, sin cambios. Numerosos linfonodos en mediastino e hiliares bilaterales de tamaño normal, que no superan los 10 mm de diámetro en su eje axial menor. Adenopatías axilares bilaterales de hasta 12 mm, que en estudio previo eran menores de 10 mm. Linfonodos retropectorales y en cadenas mamarias internas bilaterales de hasta 9 y 5 mm respectivamente, que si bien en estudio previo eran visibles, actualmente han aumentado de tamaño. Pequeña hernia hiatal por deslizamiento. No se observa lesiones óseas traumáticas ni destructivas.
Impresión: Enfermedad pulmonar intersticial fibrosante secundaria a colagenopatía, sin cambios significativos respecto a estudio previo. Adenopatías axilares bilaterales y otras más pequeñas retropectorales y en cadenas mamarias internas bilaterales. Leve a moderado derrame pericárdico. Leve aumento de calibre del tronco de la arteria pulmonar. Pequeña hernia hiatal.